Informe de TC de tórax
Hallazgos: Se obtiene contraste adecuado en la arteria pulmonar y sus ramas. Tronco de la arteria pulmonar de calibre normal (2,4 cm). No se observa defectos de llene sugerentes de trombo. No se observa dilatación de las arterias bronquiales. Pulmones bien insuflados. Banda lineal de aspecto cicatricial en el segmento anterior del lóbulo superior izquierdo. Cámaras cardiacas de tamaño normal. No se observa derrame pericárdico. La aorta y vasos supraaórticos de calibre y trayecto normal. Pequeña placa calcificada en la paredes aórticas. Bronquiectasias aisladas de paredes finas en el segmento superior del lobulo inferior derecho